Informe de TC de tórax
Descripción de hallazgos: Traqueostomía bien situada, con tubo endotraqueal con extremo a aproximadamente 31 mm de la carina. Traquea y bronquios principales permeables, con contenido hipodenso en el lumen del bronquio fuente izquierdo. Algunas imágenes de relleno alveolar bilaterales, sin variaciones significativas respecto a examen previo. Neumotórax bilateral, de mayor cuantía que en examen previo del 14 de agosto de 2013. Cambios post pleurodesis bilaterales. Tubo pleural derecho con extremo hacia la región anterior del espacio pleural bien posicionado en relación al neumotórax. Persisten numerosas imágenes quísticas parenquimatosas bilaterales, especialmente en las porciones anteriores de los campos pulmonares, compatibles con barotrauma. Estructuras del mediastino sin variaciones significativas.
Impresión: Neumotórax bilateral mayor a derecha, de mayor cuantía que en examen previo. Cambios post pleurodesis bilaterales. Resto del estudio sin variaciones significativas.